Hallazgos:
Árbol traqueo-bronquial principal permeable. Nódulos pulmonares sólidos en seguimiento han aumentado de tamaño; por ejemplo, a derecha: nódulo del segmento apical del LSD que previamente medía 9 m, actualmente mide 13 mm (Imagen 120), otro nódulo del segmento anterior del LSD que previamente medía 5 mm, actualmente mide 13 mm (Imagen 148), un nódulo del lóbulo medio que previamente medía 3 mm, actualmente mide 8 mm (Imagen 178). A izquierda el nódulo del segmento superior del LII que previamente medía menos de 2 mm, actualmente mide 6 mm (Imagen 122). Se han resuelto los focos de vidrio esmerilado de los lóbulos inferiores. Superficies pleurales y pericardio sin alteraciones. Corazón de tamaño normal. Grandes vasos mediastínicos de trayecto y calibre normales. Calcificación en la raíz aórtica. No se observa linfonodos mediastínicos mayores de 10 mm. Esqueleto torácico sin lesiones traumáticas ni destructivas. Reservorio de quimioterapia en región pectoral anterior izquierda, conectado a catéter subclavio con extremo distal en vena cava superior.

Impresión:
Nódulos pulmonares en seguimiento, que han experimentado crecimiento significativo. Resolución de focos de vidrio esmerilado bibasales.